DESCRIPCIÓN DE HALLAZGOS:
Árbol tráqueo-bronquial principal permeable, con imágenes de secreciones en tráquea distal. Placas de ateroma calcificadas parietales, con dilatación de aorta ascendente de 41 mm, sin cambios. Resto grandes vasos mediastínicos de trayecto y calibre normales. Pulmones sin imágenes de condensación. No se observan nódulos mayores de 3 mm. No se observa derrame pleural. Los linfonodos supraclaviculares, cervicales inferiores, mediastínicos y axilares han disminuido significativamente de tamaño respecto a examen previo. A modo de ejemplo, a nivel subcarinal miden 14 mm (tamaño previo de 24 mm). Corazón de tamaño normal. Leve cantidad de líquido pericárdico. Calcificaciones en arterias coronarias. Fracturas costales izquierdas antiguas.

IMPRESIÓN DIAGNÓSTICA:
Control de linfoma no Hodgkin. Linfonodos mediastínicos, axilares, supraclaviculares y cervicales inferiores de menor tamaño respecto a estudio previo. Ateromatosis aórtica. Leve dilatación de aorta ascendente, sin cambios.